TOMOGRAFÍA COMPUTADA DE TÓRAX
ANTECEDENTES: Artritis reumatoidea.
DESCRIPCIÓN DE HALLAZGOS: Tráquea y bronquios permeables. Bronquiectasias aisladas cilíndricas en el segmento basal posterior derecho y bandas parenquimatosas que corresponden a cicatrices o atelectasia subsegmentaria. No se identifican focos de condensación o nódulos mayores de 3 mm. Superficies pleurales normales. Aorta torácica y arteria pulmonar de calibre conservado. Corazón de tamaño normal. Leve engrosamiento pericárdico. No se observan adenopatías hiliares o mediastínicas. Linfonodos cervicales inferiores y axilares normales. Estructura ósea sin lesiones destructivas o infiltrativas.
IMPRESIÓN DIAGNÓSTICA: Bronquiectasias aisladas en el lóbulo inferior derecho. Leve engrosamiento pericárdico.